Tomografía computada de tórax
Descripción de hallazgos: Vía aérea principal permeable. Escasas opacidades nodulares centrolobulillares asociado a tenue vidrio esmerilado, particularmente en segmentos apical y basal posterior del lóbulo superior derecho y en segmento basal anteromedial del lóbulo inferior izquierdo. No se identifican imágenes de condensación ni nódulos pulmonares mayores de 5 mm. Superficies pleurales y pericardio sin alteraciones. Corazón de tamaño normal. Grandes vasos mediastínicos de calibre y trayecto conservados. No se observa linfonodos mediastínicos aumentados de tamaño. Algunos linfonodos hiliares izquierdos de hasta 8 mm, de discreto mayor tamaño. Esqueleto torácico sin lesiones destructivas o infiltrativas evidentes. Reservorio de quimioterapia en región pectoral derecha con extremo distal del catéter insinuado en aurícula derecha.
Impresión: Pequeñas opacidades nodulares centrolobulillares y en vidrio esmerilado de posible origen inflamatorio infeccioso. Dado antecedentes se sugiere controlar.